TC de tórax

Descripción de hallazgos:
Árbol traqueo-bronquial principal permeable. Parénquima pulmonar sin imágenes de condensación. Pequeño nódulo de 2 mm en el segmento apicoposterior de LSI (imagen 51). Corazón de tamaño normal. No se observa derrame pericárdico. Grandes vasos mediastínicos de trayecto y calibre normales No se observa linfonodos mediastínicos aumentados de tamaño. Linfonodos axilares izquierdos de hasta 11 mm. No se observa derrame pleural. Esqueleto torácico sin lesiones destructivas. Foco esclerótico en sexto arco costal anterior izquierdo que impresiona corresponder a foco de enostosis.

Impresión diagnóstica:
Pequeño nódulo pulmonar izquierdo de naturaleza indeterminada.